INFORME DE TC DE TÓRAX

HALLAZGOS:
Árbol traqueo bronquial principal permeable. No se identifican focos de condensación. Múltiples nódulos y masas pulmonares distribuidos al azar en ambos campos pulmonares compatibles con implantes secundarios, a modo de ejemplo de una lesión de 30 mm en lóbulo inferior derecho (imagen 276), y una lesión de 35 mm en la língula (imagen 297). Superficies pleurales y pericardio sin alteraciones. Corazón de tamaño normal. Grandes vasos mediastínicos de calibre y trayecto habituales. No se observa linfonodos mediastínicos aumentados de tamaño. Conglomerado adenopático en la región cervical baja izquierda, de hasta 40 mm. Extensa lesión osteolítica con componente de partes blandas, que compromete la escápula y la cabeza humeral izquierda en los segmentos visualizados. Tanto nódulos y masas pulmonares descritos como la lesión esquelética y el conglomerado de adenopatías cervicales bajas no eran visibles en estudio previo. Reservorio de quimioterapia pectoral izquierdo, con catéter en extremo distal en vena braquio cefálica izquierda.

IMPRESIÓN:
Múltiples lesiones compatibles con implantes secundarios en ambos campos pulmonares. Extensa lesión osteolítica con componente de partes blandas en humero y escapula izquierda, parcialmente visualizado en este estudio no dirigido. Conglomerado adenopático en la región cervical baja izquierda.